TC DE TÓRAX
HALLAZGOS: Tráquea y bronquios principales permeables. No se observa focos de condensación en el parénquima pulmonar. Pequeño nódulo calcificado de 2 mm en el segmento lingular superior. Pequeño nódulo de 2 mm en el plano cisural del segmento superior del lóbulo inferior izquierdo. Corazón de tamaño normal. No se identifica derrame pericárdico ni derrame pleural. No se observa linfonodos mediastínicos mayores de 10 mm de diámetro. Aorta de calibre normal.
IMPRESIÓN: Pequeño nódulo pulmonar izquierdo de naturaleza indeterminada.